HALLAZGOS:
Vía aérea principal permeable, con engrosamiento difuso de las paredes bronquiales. No se observa focos de condensación. Las masas pulmonares derechas han disminuido significativamente de tamaño, p.ej. la masa del segmento medial del lóbulo medio ha disminuido de 55 a 41 mm en su eje mayor en el plano axial, aumentando su componente hipodenso central, posiblemente por necrosis. La lesión del segmento basal posterior del lóbulo inferior derecho ha disminuido de 45 a 31 mm y otra lesión subpleural del segmento superior del lóbulo inferior derecho ha disminuido de 21 a 14 mm en su diámetro mayor. Se observa varias otras opacidades focales quísticas y subsólidas pulmonares bilaterales, la mayoría con disminución de su componente sólido. Leve enfisema pulmonar. No se observa derrame pleural. Ya no visible el nódulo pleural basal lateral derecho que captaba en PET previo ni otros nódulos pleurales. Grandes vasos mediastínicos permeables y de calibre conservado. Placas de ateroma predominantemente hipodensas en aorta descendente. Corazón de tamaño normal. No se observa derrame pericárdico. Calcificaciones coronarias. Nódulos tiroideos hipodensos a izquierda. No se observa linfonodos mediastínicos o hiliares mayores de 10 mm. Adenopatías retropectorales y axilares izquierdas de hasta 12 mm, no presentes en estudio previo. Esqueleto torácico sin lesiones destructivas. Calcificación puntiforme subcutánea superficial en la región pectoral derecha, inespecífica.

IMPRESIÓN:
Control de cáncer pulmonar, con disminución significativa de tamaño de las masas pulmonares derechas y desaparición de la lesión pleural basal derecha. Adenopatías retropectoral y axilares izquierdas, no presentes en estudio previo, inespecíficas. Enfisema pulmonar. Ateromatosis aortocoronaria. Nódulos tiroideos izquierdos.